Hallazgos: Examen técnicamente adecuado, con buena opacificación de la arteria pulmonar y sus ramas. No se observan defectos de llene en el árbol arterial pulmonar compatibles con trombos. Tronco de la arteria pulmonar de 26 mm de diámetro. Cámaras cardiacas de tamaño conservado, con relación VD/VI < 1. Grandes vasos mediastínicos sin alteraciones. Calcificaciones parietales en porción distal de aorta ascendente, arco aórtico, aorta descendente, tronco braquiocefálico derecho y arterias coronarias. La aorta mide 45 mm en su porción ascendente proximal. No se observan linfonodos mediastínicos aumentados de tamaño. Superficies pleurales y pericardio sin alteraciones. Árbol traqueo-bronquial principal permeable, con leve engrosamiento bronquial difuso. Escaso enfisema centro - lobulillar apical bilateral. No se observan imágenes de condensación ni nódulos mayores de 3 mm. Cambios degenerativos de la columna cervical y dorsal baja. Desfibrilador implantable en región pectoral izquierda, con coils en VCS y ventrículo derecho y electrodos en aurícula y ventrículo derechos. Prótesis valvular mitral. Alambres de esternotomía continuos.
Impresión: Examen sin evidencias de tromboembolismo pulmonar. Dilatación de aorta ascendente y ateromatosis cálcica aorto-coronaria Mínimo enfisema pulmonar.